Hallazgos: Árbol traqueo-bronquial principal permeable. Pulmones adecuadamente insuflados, sin imágenes de condensación. Se identifican al menos 7 nódulos sólidos en campo pulmonar derecho, el mayor de 11 mm de diámetro en el segmento posterior del LSD (imagen 123 serie1/4) y uno de similares características de base pleural a izquierda. Superficies pleurales y pericardio sin alteraciones. Corazón de tamaño normal. Grandes vasos mediastínicos de trayecto y calibre normales. Catéter venoso yugular izquierdo con extremo distal en vena cava superior y reservorio de quimioterapia en región pectoral izquierda. No se observan linfonodos mediastínicos aumentados de tamaño. Signos de mastectomía derecha. En el cuerpo vertebral D6 lateralizado a izquierda se identifica una alteración del trabeculado "en cotelé" sugerente de hemangioma vertebral. Resto del esqueleto oseo visible sin lesiones infiltrativas evidentes.
Impresión: Nódulos pulmonares bilaterales compatibles con implantes secundarios.